TC DE TÓRAX
DESCRIPCIÓN DE HALLAZGOS: Árbol tráqueo-bronquial principal permeable. Contenido con aspecto de secreciones en la tráquea. Grandes vasos mediastínicos de trayecto y calibre normal. Pulmones bien insuflados. Focos de condensación y atelectasia que comprometen ambos lóbulos inferiores. No se observan nódulos. Derrame pleural laminar izquierdo. Leve neumotórax derecho. No se observa neumotórax a izquierda. No hay linfonodos mediastínicos aumentados de tamaño. Corazón de tamaño normal. Derrame pericárdico leve. Sonda enteral con extremo distal en abdomen. Catéter venoso subclavio derecho con extremo distal en aurícula derecha. Tubo traqueal con extremo distal a 6cm de la carina. Fractura de 3° y 4° costilla izquierda en el aspecto posterior
IMPRESIÓN: Leve neumotórax derecho. Focos de condensación y atelectasia bibasales. Leve derrame pericárdico. Fracturas costales izquierdas.